Tomografía computada de tórax

Hallazgos:
Tráquea y bronquios permeables, de calibre conservado. Parénquima pulmonar de estructura normal, sin nódulos. Bandas lineales de aspecto atelectásico subsegmentario basal izquierdo. No se observa derrame pleural. Grandes vasos de trayecto y calibre conservado. No hay evidencias de tromboembolismo pulmonar. Corazón de tamaño normal. Pericardio sin alteraciones. Linfonodo paracardíaco descrito en estudio anterior de julio que medía 10 mm actualmente mide 8 mm. No se identifican lesiones óseas.

Impresión:
Linfonodo para-cardíaco de leve menor tamaño que en estudios anteriores.